Informe de TC de tórax

Antecedentes:
Neoplasia de colon. Control. Se compara con tomografía de enero de 2018.

Hallazgos:
Tráquea y bronquios permeables. No se observan focos de condensación o nódulos mayores de 3 mm. No se observa derrame pleural. Aorta torácica y arteria pulmonar de calibre conservado. Vía venosa en vena cava superior. Corazón de tamaño normal. No se observan adenopatías hiliares o mediastínicas. Linfonodos cervicales inferiores y axilares normales. Pequeños nódulos tiroideos sin cambios. Estructura ósea sin lesiones destructivas o infiltrativas evidentes.

Impresión:
Examen sin hallazgos sugerentes de diseminación en el tórax.